Informe de TC de tórax
Hallazgos: Vía aérea principal permeable. No se observa focos de condensación. Opacidades en vidrio esmerilado peribroncovasculares en el lóbulo superior derecho, especialmente en el segmento anterior y en los lóbulos inferiores. Nódulo de 4 mm en el segmento basal anterior del lóbulo inferior derecho (imagen 110). Nódulo de 4 mm en el segmento basal lateral del lóbulo inferior derecho (imagen 105). Nódulo de 4 mm en el segmento basal anteromedial del lóbulo inferior derecho (imagen 125). Pequeño nódulo de 2 mm en la língula (imagen 101). No se observa derrame pleural. Superficies pleurales lisas. Grandes vasos del mediastino permeables y de calibre conservado. Corazón de tamaño normal. Calcificaciones en las arterias coronarias. No se observa derrame pericárdico. Engrosamiento parietal asimétrico del esófago en su tercio medio, aproximadamente por debajo del nivel de la carina, con obliteración el lumen a este nivel, contactando la pared posterior del bronquio fuente izquierdo. Linfonodos mediastínicos menores de 10 mm. Linfonodo hiliar derecho de 10 mm. Nódulos hipodensos tiroideos bilaterales, mayor de 13 mm a izquierda. Esqueleto torácico sin lesiones destructivas.
Impresión diagnóstica: Engrosamiento parietal del esófago medio de aspecto neoplásico, concordante con diagnóstico de referencia. Nódulos pulmonares bilaterales de naturaleza indeterminada. Focos de vidrio esmerilado pulmonares bilaterales, que pueden ser de origen inflamatorio. Ateromatosis coronaria. Nódulos tiroideos.